Informe de TC de tórax
Hallazgos: Tráquea y bronquios principales permeables. No se observan imágenes de condensación ni nódulos sospechosos. Pericardio sin alteraciones. No se observa derrame pleural. Pequeñas hernias diafragmáticas anteriores en línea media y parasagital derecha, con contenido adiposo. Grandes vasos mediastínicos de calibre y trayecto conservados. Corazón de tamaño normal. No se observan linfonodos mayores de 10 mm. Linfonodo retro esofágico de 6 mm, inespecífico. Aumento de densidad en mediastino anterior, que impresiona corresponder a tejido tímico. Pequeña hernia hiatal por deslizamiento.
Impresión: Hernia hiatal por deslizamiento.